Descripción de hallazgos:
Árbol traqueo-bronquial principal permeable. Extensas opacidades en vidrio esmerilado de distribución difusa en ambos campos pulmonares, asociadas a engrosamiento septal y focos de relleno alveolar en los lóbulos inferiores. No se observa nódulos sospechosos. Superficies pleurales y pericardio sin alteraciones. Corazón de tamaño normal. Grandes vasos mediastínicos de trayecto y calibre normales. No se observa linfonodos mediastínicos mayores de 10 mm. Esqueleto torácico sin lesiones traumáticas infiltrativas.

Impresión diagnóstica:
Compromiso alveolar bilateral compatible con neumonía, que en contexto clínico es sugerente de infección por germen oportunista.